Informe de TC de tórax
Hallazgos: Árbol traqueo-bronquial principal permeable. No se observan imágenes de condensación ni nódulos mayores a 4 mm en el presente estudio. Neumotórax derecho de leve cuantía, con tubo de drenaje bien situado con extremo en la región lateral y superior del espacio pleural. Presencia de bula apical izquierda de 12 mm. Pleura y pericardio sin alteraciones. Corazón de tamaño conservado. Grandes vasos mediastínicos de trayecto y calibre conservado. La arteria pulmonar mide 20 mm y la aorta ascendente mide 25 mm. No se observan linfonodos mayores a 10 mm en el presente estudio. No se observan lesiones óseas destructivas.
Impresión diagnóstica: Leve neumotórax derecho con tubo de drenaje normosituado. Pequeña bula apical izquierda.